Hallazgos:
Arbol traqueo bronquial principal permeable. Nódulo subpleural de 4 mm en segmento apical del lóbulo superior derecho. No observo otros nódulos pulmonares. Aorta y arteria pulmonar de calibre normal. Corazón de tamaño normal. No hay derrame pleural ni pericárdico. Cerclaje de alambre esternal. Clips quirúrgicos sobreproyectados al apex cardiaco. No hay adenopatías mediastínicas.

Impresión diagnóstica:
Pequeño nódulo pulmonar de aspecto benigno.